TC de tórax

Hallazgos:
Atelectasias subsegmentarias en ambos lóbulos inferiores. No se observa focos de condensación. Árbol traqueobronquial principal permeable. Dilatación de la vena acigos. Cámaras cardiacas dentro de rangos normales. No se observa linfonodos mediastínicos aumentados de tamaño. Distensión esofágica con su lumen lleno de líquido. Catéter de hemodiálisis con su extremo distal en aurícula derecha, insinuándose hacia vena cava inferior. Imagen de hemangioma en el cuerpo vertebral de T8.